Informe de TC de tórax
Hallazgos: Árbol traqueo-bronquial principal permeable. Pulmones sin imágenes de condensación ni nódulos de aspecto sospechoso. No se observa derrame pleural ni neumotórax. Corazón de tamaño normal. Pericardio sin alteraciones. Grandes vasos mediastínicos de trayecto y calibre normales. Ateromatosis aórtica y de vasos supraaórticos parcialmente calcificada. No se observa linfonodos mediastínicos aumentados de tamaño. No se observa lesiones óseas destructivas.
Impresión diagnóstica: Examen sin evidencia de diseminación torácica. Leve ateromatosis aórtica y de vasos supraaórticos.